Tomografía computada de tórax
Antecedentes clínicos: Versus control colección mediastínica.
Hallazgos: Derrame pleural bilateral simétrico, sin cambios al comparar con estudio previo. Atelectasia pasiva de lóbulos inferiores asociado al derrame. No se han agregado focos de condensación. Corazón y grandes vasos sin variaciones. En la región inferior del mediastino persiste una colección que rodea el esófago, de similar cuantía que en el estudio anterior.